Descripción de hallazgos:
Examen técnicamente adecuado, con buena opacificación de la arteria pulmonar y sus ramas. No se observan defectos de llene endovasculares en el árbol arterial pulmonar compatibles con trombos. Tronco de la arteria pulmonar levemente dilatado de 31 mm de diámetro. Ambas ramas se observa dilatadas (28 mm). Hipetrofia de la pared del VD y tracto de salida. Relación VD/VI < 1. Grandes vasos mediastínicos sin alteraciones. Linfonodos mediastínicos de tamaño normal. Dilatación de la aurícula derecha. Superficies pleurales y pericardio sin alteraciones. Árbol traqueo-bronquial principal permeable. Abundantes secreciones en via aérea- Bronquios de paredes engrosadas. En ambos pulmones se observa algunas áreas de mayor transparencia y con escasos elementos vasculares lo que puede consituir un patron de atenuación en mosaico por patología de la vía aérea o vascular. Nódulos sólidos de 4 y 5 mm en el segmento superior del lóbulo inferior derecho, nódulo sólido de 4 mm en el segmento superior del lóbulo inferior izquierdo. Enfisema subpleural. Esqueleto torácico sin lesiones.

Impresión:
Signos sugerentes de hipertensión pulmonar. Examen sin evidencias de tromboembolismo pulmonar. Nódulos pulmonares de naturaleza indetermonada. Crecimiento de auricula derecha.